INFORME DE TC DE TÓRAX
DESCRIPCIÓN DE HALLAZGOS: Vía aérea principal permeable. Nódulos sólidos subpleurales en segmento anterior del lóbulo superior derecho y en língula, de 4 y 6 mm (serie 2 Imagenes 121 y 182, respectivamente) y nódulos sólidos peripericisurales de los lóbulos inferior izquierdo y medio (imagen 131,140 ), compatibles con linfonodos intrapulmonares. Nódulos calcificados bilaterales, benignos Atelectasias subsegmentarias en lóbulo medio, língula y lóbulos inferiores. Escasas densidades reticulares inespecificas corticales en el segmento basal lateral del LID. No se observa derrame pleural. Corazón de tamaño normal. Calcificaciones en el anillo de la valvula mitral y en arteria coronaria derecha. No se observa derrame pericárdico. Grandes vasos mediastínicos de calibre normal. Calcificaciones parietales de la aorta. No se observa linfonodos mediastínicos aumentados de tamaño. Esqueleto torácico sin lesiones traumáticas ni destructivas.. Granuloma hepático calcificado. Bazo aumentado de tamaño, mide 155 mm.
IMPRESIÓN: Nódulos pulmonares sólidos con características de linfonodos intrapulmonares. Atelectasias subsegmentarias bilaterales. Ateromatosis aortocoronaria. Esplenomegalia.